TOMOGRAFÍA COMPUTADA DE TÓRAX

DESCRIPCIÓN DE HALLAZGOS:
Vía aérea principal permeable, Bronquios de paredes de grosor normal. Enfisema paraseptal y centro lobulillar, con predominio de lóbulos superiores. Opacidades en vidrio esmerilados peribroncovasculares en lóbulos inferiores y superior izquierdo asociado a micronodulos centrolubulillares y algunos en vidrio esmerilado. Nódulo de 4 mm en el lóbulo superior derecho (imagen 50/163). Dos nódulos cavitados en el lóbulo superior derecho de 4 mm (imagen 52/163) y 3.6 mm (imagen 60/163), con grosor de pared de 1.4 mm. No se observa derrame pleural. Grandes vasos mediastínicos permeables y de calibre conservado. Tronco de la arteria pulmonar de calibre conservado, mide 24 mm. Corazón de tamaño conservado. Linfonodos mediastínicos de hasta 11 mm en el eje menor en la región subcarinal y para traqueal superior derecho e hiliares bilaterales de hasta 12 mm. No se observa adenopatías supraclaviculares ni axilares. Esqueleto torácico sin lesiones destructivas.

IMPRESIÓN:
Los hallazgos descritos (focos en vidrio esmerilados bilaterales, nódulos centrolubulillares, algunos en árbol en brote, nódulos cavitados en los segmentos superiores derechos y linfonodos mediatinicos e hiliares aumentados de tamaño) pueden estar en el contexto de una bronquilitis infecciosa. Considerar tubercolosis endobronquial. Enfisema pulmonar. Nódulo pulmonar derecho de naturaleza indeterminada